TC DE TÓRAX
HALLAZGOS: Árbol traqueo-bronquial principal permeable. Fino retículo bilateral de predominio periférico y basal asociado a bronquiolectasias por tracción vidrio esmerilado. No se identifica panalización. No se observa imágenes de condensación ni nódulos sospechosos. Superficie pleural y pericardio sin alteraciones. Corazón de tamaño conservado. Grandes vasos mediastínicos de calibre conservado. Placas ateroma calcificadas en el arco aórtico y en tronco braquiocefálico. Várices adyacentes al esófago distal. No se identifica adenopatías mediastínicas según criterio de tamaño. No se observa lesiones óseas traumáticas ni destructivas.
IMPRESIÓN DIAGNÓSTICA: Signos de enfermedad pulmonar difusa, con algunos elementos de fibrosis, con patrón de probable UIP. Ateromatosis de la aorta. Várices periesofágicas.